INFORME DE TC DE TÓRAX
HALLAZGOS: Traqueostomía con cánula bien posicionada. Tráquea con escasas secreciones adosadas a la pared, bronquios principales permeables. Bronquiectasia cilíndrica en segmento lateral del lóbulo medio. Foco de consolidación basal posterior del lóbulo inferior izquierdo, asociado a impactación mucosa de bronquio segmentario. Foco mal delimitado en vidrio esmerilado peribronquial en segmento lateral del lóbulo medio. No observo alteraciones a la pleura, ni pericardio. No observo adenopatías mediastínicas. Adenopatía de 15 mm en plano profundo de la axila izquierda. Fracturas en consolidación en la cabeza del húmero derecho y en los arcos anteriores de las costillas bajas.
IMPRESIÓN DIAGNÓSTICA: Focos de condensación del lóbulo inferior izquierdo y en vidrio esmerilado del lóbulo medio, de aspecto inflamatorio. Adenopatías axilares izquierdas. Bronquiectasia del lóbulo medio. Múltiples fracturas según lo descrito.